Informe de TC de tórax
Hallazgos: Vía aérea principal permeable. No se observan imágenes de condensación. Pequeño nódulo pulmonar de 2 mm en el segmento basal lateral del lóbulo inferior derecho, sin cambios desde el año 2010. No se observa derrame pleural. Aorta de calibre conservado, con placas de ateroma calcificadas parietales y en troncos supraaórticos. Tronco de arteria pulmonar de 30.5mm. Corazón de tamaño normal. Extensas calcificaciones en arterias coronarias. Linfonodos mediastínicos de tamaño normal. Cambios degenerativos en columna dorsal. Osteofitos en pared anterior de vértebras dorsales. Clips quirúrgicos en lecho vesicular.
Impresión: Pequeño nódulo pulmonar derecho de comportamiento benigno (sin cambios de tamaño desde 2010). Ateromatosis cálcica aórtica, de troncos supraaórticos y de arterias coronarias.